Descripción de hallazgos:
Reservorio de quimioterapia en region pectoral izquierda con extremo distal en vena cava superior. Árbol tráqueo-bronquial principal permeable. Grandes vasos mediastínicos de trayecto y calibre normal. Defecto de llene alargado de 5 x 1 cm. a nivel de vena cava superior y aurícula derecha, compatible con trombo intraluminal. Pulmones sin áreas de condensación. Nódulo de 2.5 mm en el segmento anterior del lóbulo superior derecho. Nódulos de 3 y 1.8 mm en el segmento lateral del lóbulo inferior derecho. Nódulo de 1.3 mm en el segmento anterior del lóbulo superior izquierdo Derrame pleural bilateral, mayor a izquierda, con leve atelectasia pasiva de los segmentos basales del pulmón izquierdo. Banda parequimatosa en segmento lingular inferior, compatible con banda atelectasica. No se observa linfonodos mediastínicos aumentados de tamaño. Corazón de tamaño normal. Derrame pericardico leve.

Impresión diagnóstica:
Trombo intraluminal en vena cava superior y auricular derecha Nódulos pulmonares de naturaleza indeterminada. Derrame pleural bilateral, mayor a izquierda. Derrame pericardico leve.